INFORME DE TC DE TÓRAX
ANTECEDENTES CLÍNICOS: Linfoma del manto. Control.
HALLAZGOS: Tráquea y bronquios permeables. Parénquima pulmonar sin focos de condensación ni nódulos mayores 3 mm. Bandas atelectásicas subsegmentarias basales bilaterales. Superficies pleurales normales. Vía venosa en vena cava superior. Aorta torácica y arteria pulmonar de calibre conservado. Corazón de tamaño normal. Linfonodos hiliares y mediastínico de tamaño normal. No se observan adenopatías cervicales. Adenopatía axilar izquierda de menor tamaño, mide 10 mm en este control (imagen 193). Estructura ósea sin lesiones destructivas o infiltrativas. Hernia diafragmática posterior mayor tamaño a derecha con contenido adiposo.
IMPRESIÓN: Adenopatía axilar izquierda de menor tamaño.